Tomografía computada de tórax
Hallazgos: Árbol tráqueo-bronquial principal permeable. Pulmones bien insuflados, sin imágenes de condensación. Presenta áreas de atenuación en vidrio esmerilado de predominio centrolobulillar en segmentos superiores, ya visibles en estudio previo. Múltiples nódulos centrolobulillares, algunos con morfología en árbol en brote y atenuación en vidrio esmerilado en segmentos superior, basal lateral y medial del LID. Nódulo de 4 mm en segmento apicoposterior del LSI, sin cambios Nódulo de 5 mm pericisural en segmento superior de LII, sin cambios Nódulo de 5 mm en segmento anteromedial del LII, sin cambios No se observa derrame pleural. Ateromatosis calcica aórtica cayado y aorta descendente. La aorta ascendente mide 44 mm. Tronco de la arteria pulmonar de calibre en límite normal superior, mide 30 mm. Corazón aumentado de tamaño de forma global. Calcificación valvular aórtica. Adenopatías mediastínicas en ubicación paratraqueal inferior bilaterales, de hasta 11 mm. Tiroides aumentada de tamaño con nódulos tiroideos en ambos lóbulos. Posición escoliótica en columna dorsal de convexidad derecha. Fusión de los arcos costales posteriores 2, 3 y 4 a derecha.
Impresión: Los hallazgos descritos en parénquima pulmonar derecho, son compatible con cuadro infeccioso. Correlacionar con antecedentes clínicos. Signos de bronquiolitis en los lóbulos superiores mayor a izquierda, ya visibles en estudio previo. Adenopatías mediastínicas. Nódulos pulmonares de naturaleza indeterminada sin cambios. Leve dilatación de aorta ascendente. Cardiomegalia. Signos de valvulopatía aórtica. Ateromatosis cálcica del cayado y aorta descendente. Bocio multinodular. Fusión costal a derecha.